Descripción de hallazgos:
Extenso derrame pleural bilateral. Fenómenos de atelectasia pasiva en ambos lóbulos inferiores secundario a los derrames pleurales. No se observa masas ni nódulos pulmonares. Banda atelectásica en el segmento lingular inferior. También se observa banda atelectásica en lóbulo medio. Las estructuras vasculares mediastínicas no presentan alteraciones. No se observa linfonodos mediastínicos aumentados de tamaño. Cámaras cardíaca de tamaño normal. No se observa derrame pericárdico.